TOMOGRAFÍA COMPUTADA DE TÓRAX

HALLAZGOS:
Arteria pulmonar de calibre normal, permeable, adecuadamente contrastada. No se observan defectos de llenado sugerentes de trombopembolismo pulmonar. Aorta de calibre normal con placas calcificadas en su pared. Corazón levemente aumentado de tamaño a expensas de cavidades izquierdas No se observan adenopatías mediastínicas. Traquea y bronquios principales permeables. Bandas lineales de aspecto cicatricial en lóbulo superior derecho. Bandas atelectasicas lineales basales izquierdas. Pequeños nodulos centrolobulillares en ambos lobulos inferiores que pudiesen ser de origen infeccioso. Nodulos de 5 mm en el segmento apical del lobulo superior, de 3 mm en lobulo medio y de 10 mm subpleural basal posterior derechos. No se observan focos de condensacion ni derrame pleural.

IMPRESIÓN DIAGNÓSTICA:
Examen sin signos de tromboembolismo pulmonar. Leve cardiomegalia. Nodulos centrolubulillares que pudiesen ser de etiologia infecciosa. Nodulos pulmonares derechos de naturaleza indeterminada.